TC de tórax
Hallazgos: Árbol tráqueo-bronquial principal permeable. Pulmones bien insuflados, sin imágenes de condensación. Persisten las opacidades reticulares periféricas bilaterales de predominio en las bases, con áreas en vidrio esmerilado, asociado a bronquiectasias y bronquiolectasias por tracción. No se identifican áreas de panalización. Áreas de enfisema paraseptal de predominio en lóbulos superiores. Nódulos pulmonares bilaterales, estables en número y tamaño. No se observa derrame pleural. No se observa linfonodos mediastínicos aumentados de tamaño. Esófago dilatado en todo su trayecto. Grandes vasos mediastínicos de trayecto y calibre normal. Corazón de tamaño normal. Fractura de la 8 costilla derecha con formación de callo óseo y leve reabsorción de los extremos.
Impresión: Signos de enfermedad pulmonar difusa con elementos de fibrosis, sugerente de NSIP fibrosa, sin cambios significativos al comparar con examen previo. Enfisema pulmonar leve. Nódulos pulmonares bilaterales de naturaleza indeterminada, estables desde Marzo de 2012. Dilatación esofágica. Fractura costal derecha.